TC de tórax

Hallazgos:
Arbol traqueo bronquial, principal permeable. Opacidades focales de bordes espiculados en ambos lóbulos superiores y segmento superior del lóbulo inferior izquierdo, el mayor a derecha de 21 mm y a izquierda 16 mm, con distorsión del parénquima adyacente y varias lesiones nodulares satélites, algunas de ellas calcificadas. De estas últimas, la de mayor tamaño mide 10 mm y se ubica en el segmento apicoposterior del LSI.. Ennfisema centro lobulillar y enfisema paraseptal comprometiendo en mayor medida los lóbulos superiores. Superficie pleural y pericárdica sin alteraciones. Grandes vasos mediastínicos de calibre y trayecto conservado. Algunas placas calcificadas ateromatosas en arco aórtico. Silueta cardiaca de tamaño normal. El mediastino presenta linfonodos hiliar derecho aumentado de tamaño, hasta 10 mm. Resto de linfonodos mediastínicos son de tamaño normal. Sonda enteral a través de esófago, avanzado hasta intestino delgado. Estómago poco distendido con cuerpo y fondo ascendido y volvulado en hemitórax derecho, sin signos de complicación. Aplastamiento de las plataformas vertebrales superiores de D7, D9 y L2.

Impresión diagnóstica:
El conjunto de lesiones pulmonares son sugerentes de lesiones cicatriciales y granulomatosas, posiblemente secuelas de TBC, sin poder descartar actividad con este método. No es posible desechar por completo la posibilidad de que alguna de las lesiones nodulares no calcificadas corresponda a lesión neoplásica por lo que se sugiere control. Enfisema pulmonar Hernia hiatal gástrica sin signos de complicación. Ateromatosis aórtica.